Tomografía computada de tórax

Hallazgos:
El nódulo pulmonar del lóbulo superior derecho no presenta cambios de morfología ni tamaño, mide 2 cm de diámetro. Las pequeñas opacidades nodulares subpleurales en el lóbulo superior derecho no presentan cambios. Nódulo subpleural en el lóbulo medio de 7 mm, también sin variaciones. Escasas imágenes de enfisema pulmonar. No han aparecido otros nódulos. Superficies pleurales normales. El conglomerado de adenopatias mediastínicas actualmente mide 3.5 cm al mismo nivel que fue medido el examen anterior, antes media 3.8 cm. Ateromatosis aortica y de arterias coronarias. Corazón de tamaño normal. Glándulas suprarrenales sin alteración.

Impresión diagnóstica:
Nódulo pulmonar derecho estable al comparar con estudio previo. Conglomerados de adenopatías mediastínicas de leve menor tamaño que en estudio anterior.